TOMOGRAFÍA COMPUTADA DE TÓRAX

HALLAZGOS:
Pulmones adecuadamente insuflados, no se observan nódulos pulmonares sospechosos. Pequeños nódulos calcificados periféricos de aspecto residual en lóbulo medio y lóbulo inferior derecho. Superficies pleurales, pericardio sin alteraciones. No hay adenopatías mediastínicas. Ateromatosis calcificada de arco aórtico y arterias coronarias. No se demostró lesiones óseas destructivas en el tórax.

IMPRESIÓN:
Ateromatosis aortocoronaria. No se demostró diseminación torácica.